TC de tórax
Hallazgos: Tráquea y bronquios principales permeables. Pulmones regularmente insuflados, presentan engrosamiento de las paredes bronquiales y áreas de atrapamiento aéreo especialmente hacia los lóbulos inferiores. En el lóbulo superior derecho hay un nódulo de forma irregular, que mide aproximadamente 12 mm, con opacidades en vidrio esmerilado adyacentes. Los engrosamientos pleurales que son descritos en estudio previo han aumentado francamente de tamaño, uno ubicado adyacente al lóbulo medio tiene un espesor de 8 mm, y otro a nivel del lóbulo inferior derecho más de 1 cm, este último con extensión hasta contactar el plano vascular intercostal, lo que no era evidente en estudio previo. También existe un nódulo en el plano cisural derecho, más probablemente de origen pleural. Persiste secuela retráctil de la región medial del lóbulo superior derecho sin variación. En el mediastino hay una extensa adherencia de la aorta ascendente y pared libre del ventrículo derecho al esternón, post quirúrgica, sin demostrar adenopatías o masas mediastínicas. No hay derrame pleural. Hemidiafragma izquierdo elevado.
Impresión diagnóstica: Lesiones pleurales que han aumentado de tamaño, sugerentes de implantes secundarios. Nódulo del lóbulo superior derecho, probablemente en este mismo contexto. Parálisis frénica izquierda, sin variación.